Informe de TC de tórax
Descripción de hallazgos: Árbol traqueo-bronquial principal permeable. Pulmones hipoinsuflados, sin imágenes de condensación ni nódulos pulmonares mayores de 5 mm de diámetro. Retículo subpleural bilateral de predominio en ambas bases pulmonares asociado a leve vidrio esmerilado adyacente. No se identifica derrame pleural. Pericardio sin alteraciones. Corazón de tamaño normal. Ateromatosis mixta aórtico-coronario y de grandes vasos mediastínicos. Grandes vasos mediastínicos de trayecto y calibre normales. Tronco de la arteria pulmonar de 26 mm de diámetro. No se observan linfonodos mediastínicos aumentados de tamaño. Esqueleto torácico con cambios degenerativos, sin lesiones traumáticas ni destructivas evidentes.
Impresión diagnóstica: Retículo subpleural bilateral asociado a leve vidrio esmerilado, que puede estar en contexto de hipoinsuflación versus enfermedad pulmonar intersticial difusa. Ateromatosis aórtico-coronario y de grandes vasos mediastínicos.